Tomografía computada de tórax
Descripción de hallazgos: Tubo traqueal que contacta pared traqueal derecha, a 20 mm de la carina. Derrame pleural derecho de significativa menor cuantía que en TC previa. Mínimo derrame a izquierda. Atelectasia parcial de lóbulos inferiores bilateral con broncograma aéreo. Corazón aumentado de tamaño sin cambios. Derrame pericárdico leve. Tronco bovino de ramas del arco aórtico como variante. El tronco de la arteria pulmonar mide 30 mm y la aorta ascendente mide 32 mm. Calcificaciones parietales aórticas y de arterias coronarias. No se observan linfodonos mediastínicos mayores a 10 mm. de diámetro. Sonda gástrica con su extremo distal en estómago. Catéter venoso yugular derecho con su extremo distal insinuado en vena cava superior. Aplastamiento cuerpo vertebral T12. Suturas de esternotomía continuas.
Impresión: Atelectasia parcial de lóbulos inferiores. Derrame pleural marginal bilateral. Ateromatosis coronaria y aórtica.